Tomografía computada de tórax
Hallazgos: Árbol traqueo bronquial principal permeable, con algunas secreciones en tráquea distal. Resolución del foco de condensación del lóbulo superior derecho, persistiendo tenues opacidades en vidrio esmerilado de aspecto residual. Se observa además otras opacidades en vidrio esmerilado difuso bilaterales, de distribución parcheada, asociadas a discreto engrosamiento septal. Derrame pleural bilateral sin signos de loculación, de moderada cantidad a derecha y algo mayor que en examen previo, con atelectasia pasiva del lóbulo inferior. A izquierda el derrame es laminar, sin cambios significativos. Grandes vasos mediastínicos de calibre y trayecto normal. Ateromatosis cálcica aórtica. Corazón de tamaño normal. Linfonodos mediastínicos de hasta 9 mm. Linfonodos hiliares bilaterales, de mayor tamaño a izquierda, alcanzando hasta 13 mm, no evidentes en examen previo. Pericardio y superficie pleural sin alteraciones. Esqueleto torácico sin lesiones traumáticas ni infiltrativas evidentes. Línea venosa subclavia derecha, con extremo distal en vena cava superior. Pequeño nódulo de de 15 mm con densidad de tejido adiposo en el músculo subescapular izquierdo, compatible con lipoma intramuscular.
Impresión diagnóstica: Resolución casi completa del foco de condensación del LSD. Derrame pleural bilateral, laminar izquierdo y en cantidad moderada a derecha, este último de leve mayor cuantía respecto a examen previo. Vidrio esmerilado bilateral, inespecífico. Resto sin variaciones significativas.